Hallazgos:
Árbol traqueo-bronquial principal permeable. Pequeña bulla apical subpleural derecha de 17 mm. No observo imágenes de condensación ni nódulos mayores de 5 mm. Superficies pleurales y pericardio sin alteraciones. Corazón de tamaño normal. Grandes vasos mediastínicos de trayecto y calibre normal. El tronco de la arteria pulmonar mide 20 mm. Adenopatía prevascular de 13 mm. No identifico otros linfonodos mediastínicos ni hiliares aumentados de tamaño. Linfonodos axilares bilaterales menores de 10 mm, algunos de morfología algo redondeada. Esqueleto torácico sin lesiones de aspecto destructivo ni infiltrativo evidentes.

Impresión:
Adenopatía prevascular, inespecífica. Pequeña bulla apical derecha.